HALLAZGOS:
Examen técnicamente adecuado, con buena opacificación de la arteria pulmonar y sus ramas. No se observa defectos de llene sugerentes de trombos. Tronco de la arteria pulmonar mide 22 mm. Grandes vasos mediastínicos de calibre y trayecto normal. Cámaras cardíacas de tamaño normal, con relación VD/VI < a 1. Pericardio fino. Superficies pleurales sin alteraciones. No se observa adenopatías mediastínicas. Vía aérea central permeable. Tenues y pequeñas opacidades parcheadas en vidrio esmerilado en la periferia del LID que comprometen menos del 5% del parénquima pulmonar. No se observa condensaciones ni nódulos sospechosos. No se observa lesiones óseas de aspecto agresivo.

IMPRESIÓN DIAGNÓSTICA:
Sin evidencia de tromboembolismo pulmonar. Hallazgos pulmonares altamente sugerentes de neumonía por COVID-19, con pequeños focos neumónicos en LID en evolución.